Hallazgos:
Árbol traqueo-bronquial principal permeable. Opacidades en vidrio esmerilado en el aspecto posterolateral del lóbulo superior izquierdo, periféricas. No identifico nódulos sospechosos de malignidad. Superficies pleurales y pericardio sin alteraciones. Corazón de tamaño normal. Grandes vasos mediastínicos de calibre y trayecto conservado. No identifico adenopatías mediastínicas. Esqueleto torácico sin lesiones óseas traumáticas ni destructivas.

Impresión:
Opacidades en vidrio esmerilado de la periferia lóbulos de izquierdo, que podrían corresponder a focos de contusión pulmonar.